TC de tórax

Hallazgos:
Arbol tráqueo bronquial principal permeable. No se observa foco de condensación pulmonar. No se observa derrame pleural. Las estructuras vasculares mediastínicas no presentan alteraciones salvo algunas placas calcificadas en las paredes aórticas. No se observa linfonodos mediastínicos aumentados de tamaño. Cámaras cardiacas de tamaño normal. No se observa derrame pericárdico.